DESCRIPCIÓN DE HALLAZGOS: Árbol traqueobronquial principal permeable. Pulmones insuflados, persiste consolidación periférica organizada pequeña en lóbulo inferior izquierdo (imagen 248), sin variación. No observo masas pulmonares. Las superficies pleurales, y el pericardio no muestran alteraciones. Corazón de tamaño normal. No hay linfoadenopatías hiliares ni mediastínicas. En la estructura ósea del tórax no se observan lesiones destructivas.
IMPRESIÓN: Sin evidencia de diseminación torácica.